Tomografía computada de tórax
Descripción de hallazgos: Árbol tráqueo-bronquial principal permeable. Grandes vasos mediastínicos de trayecto y calibre normal. Dos nódulos de 3 mm y uno de 4 mm en el segmento superior del lobulo inferior derecho. Nódulo de 5 mm en el segmento basal medial del lobulo inferior derecho. No se observa derrame pleural. Linfonodo paracardiaco derecho de 7 mm en el eje menor. Corazón de tamaño normal.
Impresión: Pequeños nódulos pulmonares de naturaleza indeterminada.